Tomografía computada de tórax
Descripción de hallazgos: Traquea y bronquios principales permeables. Pequeño nódulo de 5 mm en el lóbulo superior derecho. En ambos pulmones se observa opacidades lineales de predominio cortical algo mayor en las regiones inferiores de ambos pulmones, las que se asocian a bronquioloectasias por tracción y tenue aumento de densidad en vidrio esmerilado en estas mismas zonas. Hay escaso compromiso de las regiones peribroncovasculares. No se observan opacidades centro lobulillares ni zonas de atrapamiento aéreo. Superficies pleurales normales. Grandes vasos de configuración y calibre conservado. Corazón de tamaño normal. Ateromatosis aórtica y de arterias coronarias. No se observan linfonodos hiliares o mediastínicos aumentados de tamaño.
Impresión: Hallazgos compatibles con enfermedad pulmonar intersticial cuyas características no son típicas UP. Podría corresponder a una NSIP. Parece menos probable una neumonitis por hipersensibilidad crónica.